Descripción de hallazgos: Aorta torácica de calibre y trayecto conservados en todos sus segmentos, con algunas placas ateromatosas calcificadas y de troncos supraaórticos. Venas subclavias, yugulares internas, braquiocefálica y vena cava superior permeables. Catéter de hemodiálisis yugular derecho con extremo distal en aurícula derecha. Enfisema de partes blandas y líquido laminar cervical inferior derecho. Tronco de la arteria pulmonar de 25 mm de diámetro, sin trombos en sus ramas principales. Corazón de tamaño normal, ateromatosis cálcica coronaria. Linfonodos mediastínicos de tamaño normal, aumento de cantidad de tejido adiposo en el mediastino. Superficies pleurales y pericardio sin alteraciones. Árbol traqueo-bronquial principal permeable. Bandas atelectasicas bibasales, no se identifica imágenes de condensación ni nódulos sospechosos. Mínimo enfisema pulmonar paraseptal. Secuelas de fracturas del sexto y noveno arcos costales derechos. Calcificaciones mamarias derechas.
Impresión diagnóstica: Ateromatosis aortocoronaria y de troncos supraaórticos. Mínimo enfisema pulmonar.